Tomografía computada de tórax

Hallazgos:
Tráquea y bronquios principales permeables y de calibre conservado. Pequeños nódulos de naturaleza indeterminada en el lóbulo medio de 3 y 4 mm. Nódulo de 2 mm en el segmento anterior del lóbulo superior derecho. Grandes vasos de configuración y calibre conservado. Ateromatosis aórtica. Corazón de tamaño normal. No se observan linfonodos hiliares o mediastínicos aumentados de tamaño. Tiroides aumentada de tamaño, de aspecto heterogéneo y con una calcificación gruesa en el lóbulo derecho. Espondilosis y acentuación de la cifosis dorsal.

Impresión:
Pequeños nódulos pulmonares derechos de naturaleza indeterminada. Ateromatosis aórtica.